Informe de TC de tórax
Hallazgos: Vía aérea principal permeable, algunas secreciones adosadas a la pared de tráquea. Pulmones poco insuflados. Han disminuido de tamaño y densidad los focos de relleno alveolar, persiste condensación atelectásica casi completa del lóbulo inferior derecho, y atelectasias subsegmentarias en el lóbulo inferior izquierdo. No se identifica neumotórax. Derrame pleural laminar derecho, menor que en estudio previo. Corazón de tamaño normal. No se identifica derrame pericárdico. Grandes vasos mediastínicos de trayecto y calibre normales. No se observan linfonodos mediastínicos aumentados de tamaño. Fractura por aplastamiento de T7, fracturas costales bilaterales y lipoma subescapular derecho sin cambios. Vía venosa central subclavia derecha con extremo distal en unión cavo atrial. Sonda por esófago, avanzada a estómago.
Impresión: Disminución significativa de focos de relleno alveolar. Resto del examen sin variaciones significativas.